Hallazgos:
Árbol traqueo-bronquial principal permeable. Engrosamiento difuso de la pared traqueal y de bronquios principales hasta 5 mm de espesor, con algunas calcificaciones, sin compromiso de la pared membranosa, determina disminución del diámetro transverso de la tráquea hasta 6 mm y del origen de los bronquios para el LSD y LM; en espiración se observa colapso del origen de los bronquios lobares derechos. Algunas calcificaciones en el lumen del bronquio segmentario basal anterior del lóbulo inferior derecho, todos hallazgos ya presentes en estudios previos desde 2018. No se observan focos de condensación. Micronódulos en la superficie pleural de los lóbulos superiores y varios nódulos sólidos menores de 5 mm bilaterales, que no han variado de tamaño ni morfología respecto a estudio previo. No han aparecido nuevos nódulos. Leve aumento del retículo subpleural en los lóbulos inferiores, asociado a tenue vidrio esmerilado, sin bronquiectasias por tracción ni panal, que persiste en adquisición en prono. Corazón de tamaño normal. Calcificaciones en arterias coronarias Grandes vasos mediastínicos de calibre conservado. Calcificaciones parietales aórticas y en troncos supraaórticos. Catéter de quimioterapia supraclavicular derecho con extremo distal en vena cava superior. No se observa adenopatías mediastínicas, hiliares ni axilares. Esqueleto torácico sin lesiones de aspecto agresivo.

Impresión:
Hallazgos compatibles con traqueobroncopatía osteocondroplástica, según lo descrito. Pequeños nódulos pulmonares bilaterales sin cambios. Enfermedad pulmonar intersticial con patrón indeterminado para neumonía intersticial usual. Ateromatosis aortocoronaria.